Informe de TC de tórax

Hallazgos:
Aorta de trayecto y calibre normal. Mide 2.3 cm a nivel del anillo valvular, 2.9 cm en la porción sinusal y 2.3 cm en la unión sino-tubular, 2.4 cm en el tercio medio de la porción ascendente, 2.4 cm previo a la emergencia del tronco arterial braquiocefálico, 2 cm en aorta descendente distal a la emergencia de la arteria subclavia, 2.1 cm en el tercio medio de la aorta descendente y 1.9 cm en la unión toraco-abdominal. El grosor de sus paredes se observa normal. La arteria pulmonar se observa de calibre normal. No se observa imágenes de estenosis en sus ramas principales ni segmentarias. Cámaras cardíacas de tamaño normal. Insuflación pulmonar adecuada. Bronquioectasias cilíndricas en el segmento apical y posterior del lóbulo superior derecho. En el vértice de este lóbulo se observa algunas densidades lineales de aspeccto residual. También se observan algunas bronquioectasias quísticas y varicosas en lóbulo medio y segmento lingular inferior. No se observa derrame pleural. No se observa linfonodos mediastínicos aumentados de tamaño.